Informe de TC de tórax
Descripción de hallazgos: Tráquea y bronquios principales de configuración normal. Enfisema centrolobulillar y paraseptal de predominio en vértice pulmonar derecho. En las regiones subpleurales de ambos pulmones se identifican densidades lineales de patrón retículo intralobulillar, asociado a bronquiectasias por tracción de distribución parcheada y algunas áreas de panalización. Este patrón ha aumentado en comparación con exámenes previos y han aparecido signos de fibrosis. No se identifican signos de derrame pleural o neumotórax. Aorta torácica, arteria pulmonar y troncos arteriales supraaórticos de calibres conservados y permeables. Corazón de tamaño normal. No hay derrame pericárdico. Linfonodos mediastínicos de hasta 6 mm en espacio prevascular, ventana aortopulmonar y paratraqueales izquierdos. En cortes cervicales se observan algunas imágenes nodulares en ambos lóbulos tiroídeos.
Impresión diagnóstica: Examen sin hallazgos de diseminación intratorácica de patología de base. Signos de enfermedad pulmonar intersticial con fibrosis que ha progresado al comparar con exámenes anteriores. Nódulos tiroídeos.